Hallazgos:
Tubo traqueal bien posicionado. Impactaciones mucosas traqueobronquiales de mayor cuantía en bronquios fuentes, identificando a derecha un tapón mucoso. Las imágenes de condensación del lóbulo superior derecho se mantienen de similar extensión, persistiendo la ausencia de captación central del medio contraste e identificando tenue realce periférico. No han aparecido nuevos focos de condensación Han disminuido las áreas de opacidad en vidrio esmerilado del lóbulo superior derecho. Las pequeñas imágenes parenquimatosas hiperdensas periféricas de aspecto vascular sugerentes de sangrado, permanecen sin variación. Se ha retirado uno de los tubos de drenaje pleural, observando leve cantidad de líquido residual del trayecto en la pared torácica derecha. El tubo pleural basal derecho permanece sin cambios de posición. El derrame pleural derecho leve, no ha variado significativamente de cuantía, persistiendo las áreas densas en su espesor compatibles con contenido hemático. Leve mayor engrosamiento de las superficies pleurales. Pericardio sin cambios. Persiste la atelectasia del lóbulo medio y lóbulo inferior sin variación significativa, con realce parenquimatoso que impresiona adecuado. Grandes vasos mediastínicos permeables. Adenopatías mediastínicas sin cambios significativos. Leve aumento de tamaño de las adenopatías cervicales inferiores, las de mayor tamaño a miden hasta 11 mm. Catéter venoso yugular derecho con extremo distal en vena cava superior y línea venosa central izquierda con extremo distal en aurícula derecha. Sonda enteral avanzada al abdomen.

Impresión:
Extensa condensación en el lóbulo superior derecho sospechosa de un hematoma intraparenquimatoso permanece de similar extensión, sin embargo la ausencia persistente de realce central y en refuerzo periférico sugieren considerar licuefacción. Leve derrame pleural derecho con contenido hemático sin cambios significativos. Atelectasia de lóbulo medio y lóbulo inferior derecho sin cambios, con tapón mucoso en bronquio fuente derecho. Resto del estudio sin variaciones.